TC DE TÓRAX

HALLAZGOS:
Tubo traqueal bien posicionado. Con respecto a estudio previo persiste patrón de relleno alveolar multifocal y prácticamente difusos en ambos campos pulmonares, presenta menor extensión y menor densidad con respecto a estudio previo. No se agregado lesiones pulmonares nuevas ni áreas de cavitación. Derrame pleural bilateral de escasa cuantía. Derrame pericárdico mínimo. Corazón aumentado de tamaño, signos tomográficos de anemia. Calcificación de arteria coronaria DA, arco aórtico y aorta descendente. Vía venosa yugular bilateral, ambas con extremo en vena cava superior. Sonda enteral por esófago torácico con extremo a nivel del estómago. Las imágenes del abdomen superior muestran distensión de la vesícula biliar, que contiene imágenes densas que puede corresponder a cálculos, además de ascitis en hemiabdomen superior.

IMPRESIÓN DIAGNÓSTICA:
Patrón de relleno alveolar multifocal, de menor extensión y densidad que estudio previo. Derrame pleural bilateral leve. Cardiomegalia. Ateromatosis aorto coronaria. Ascitis, posible colelitiasis.